Descripción de hallazgos:
Vía aérea principal permeable. Pequeños focos de condensación derechos nodulares en contacto con la superficie pleural en los segmentos basales anterior y posterior del lóbulo inferior derecho. Bandas atelectásicas bibasales. No se observa derrame pleural. Corazón de tamaño normal. No se observa derrame pericárdico. Grandes vasos mediastínicos de trayecto y calibre normal. No se observa linfonodos aumentados de tamaño. Esqueleto torácico sin lesiones traumáticas ni estructuras.